Tomografía computada de tórax
Descripción de hallazgos: Árbol tráqueo-bronquial principal permeable, con algunas secreciones en tráquea distal y bronquio principal derecho. No se observa imágenes de condensación. Atelectasia subsegmentaria en segmento anterior del lóbulo superior derecho. Patrón de atenuación en mosaico, con áreas de atrapamiento aéreo en espiración, las que muestran disminución del calibre de los vasos. Nódulos pulmonares sólidos poligonales, en la base derecha, uno subpleural basal posterior derecho de 5 mm (imagen 178), y otros 3 nódulos menores a 4 mm en segmento basal-lateral derecho (imagen 196) y segmento basal posterior del mismo lado (imagen 212 y 216). En el lóbulo inferior inquierdo, se identifican 6 nódulos, que miden 4 mm (imagen 163), 7 mm. (imagen 178), 5 mm (imagen 199), 6 mm (imagen 217), y otro menor a 4 mm (imagen 240). Superficies pleurales y pericardio sin alteraciones. No se observa derrame. Corazón de tamaño normal. Grandes vasos mediastínicos de calibre y trayecto conservado. El tronco de la arteria pulmonar mide 29 mm. No se observa linfonodos mediastínicos mayores de 10 mm. Nódulo tiroideo exofítico de aproximadamente 21 mm. Cambios degenerativos en columna dorsal. No se observa lesiones óseas destructivas.
Impresión: Signos de enfermedad de la vía aérea pequeña, patrón de bronquiolitis obliterante. Nódulos pulmonares bilaterales, de naturaleza indeterminada. Nódulo tiroideo que se sugiere estudiar dirigidamente con ultrasonido.